TC de tórax

Descripción de hallazgos:
Examen técnicamente adecuado, con buena opacificación de la arteria pulmonar y sus ramas. No se observan defectos de llene en el árbol arterial pulmonar compatibles con trombos. Tronco de la arteria pulmonar de 24 mm de diámetro. Cámaras cardiacas de tamaño levemente aumentado a expensas de la aurícula izquierda, con relación VD/VI < 1. Cambios post quirúrgicos de resección quirúrgica parcial del lóbulo inferior izquierdo. Masa pulmonar un en el segmento superior del lóbulo inferior derecho que mide 51 x 37 x 61 mm, cavitada, que se extiende hacia el hilio derecho pero que se encuentra a más de 2 centímetros de la carina. se observa además una segunda lesión nodular, rodeada por un halo de vidrio esmerilado, irregular que mide 20 x14 mm en segmento anterior del LSD. Persiste pequeño nódulo de 6 mm lingular (Imagen 120) Extenso enfisema centroacinar y paraseptal principalmente en los lóbulos superiores de ambos pulmones. Discreto engrosamiento del intersticio intralobulillar asociado a algunas bronquiectasias por tracción y lesiones de aspecto quístico en el lóbulo inferior izquierdo, sin gradiente apicobasal. Conglomerado de adenopatías hiliares, subcarinales y paratraqueales inferiores derechas. Algunas adenopatías prevasculares, peri esofágicas y axilares. Grandes vasos mediastínicos sin alteraciones. Ateromatosis aórtica y de vasos supraaórticos. Contenido endoluminal hipodenso de la vena braquiocefálica izquierda con paso de contraste escaso, sugerente de trombosis parcialmente recanalizada. Árbol traqueo-bronquial principal permeable. Esqueleto torácico sin lesiones destructivas. Cambios degenerativos en columna dorsal, con severa disminución del espacio discal T11-T12, sin cambios. Fracturas antiguas de los arcos costales bilaterales. Hernia hiatal con leve descenso del fondo gástrico.

Impresión:
Examen sin evidencias de tromboembolismo pulmonar. Neoplasia cavitada del segmento superior de LID de mayor tamaño que en estudio previo y lesión nodular con borde en vidrio esmerilado del segmento anterior del LSD con aspecto de lesión neoplásica secundaria. Nódulo pulmonar lingular . Adenopatías hiliares y mediastínicas derechas. Enfisema pulmonar bilateral moderado asociada a elementos de fibrosis basales. Leve cardiomegalia a expensas de la aurícula izquierda. Imagen sugerente de trombosis parcialmente recanalizada de la vena braquiocefálica izquierda. Esteatosis hepática difusa.